TC DE TÓRAX
HALLAZGOS: Vía aérea principal permeable. No se observa focos de condensación ni nódulos sospechosos. Nódulo calcificado del segmento basal posterior derecho, benigno. Resolución completa de las tenues opacidades en vidrio esmerilado peribroncovasculares del LID. Superficies pleurales y pericardio sin alteraciones. Corazón de tamaño normal. Grandes vasos mediastínicos de trayecto y calibre normales. No se observan linfonodos mediastínicos aumentados de tamaño. Esqueleto torácico sin lesiones de aspecto agresivo.
IMPRESIÓN: Sin evidencia de diseminación secundaria. Resolución de las tenues opacidades del lóbulo inferior derecho.